Descripción de hallazgos: Árbol traqueo-bronquial principal permeable. Opacidades en vidrio esmerilado de preferencia peribronquiales en el segmento superior del LID. Imagen quística de 25 mm en el segmento superior del LID, sin cambios respecto a examen previo. Nódulos pulmonares bilaterales, sin cambios respecto examen previo. Atelectasias subsegmentarias en lóbulos inferiores. Leve derrame pleural bilateral, mayor que en examen previo. Corazón de tamaño normal. Leve cantidad de líquido pericárdico. Grandes vasos mediastínicos de trayecto y calibre normales. Leve ateromatosis cálcica aórtica Linfonodos mediastínicos de tamaño conservado. Esqueleto torácico con alteración difusa concordante con el diagnóstico de referencia..
Impresión: Opacidades en vidrio esmerilado en el LID, que puede ser de origen infeccioso. Derrame pleural bilateral, mayor que en examen previo. Resto del examen sin cambios significativos respecto a control previo.